Tomografía computada de tórax
Hallazgos: Artefacto de movimiento que limita el estudio. Vía aérea central permeable. Retículo subpleural asociado a bronquielectasias por tracción y quistes periféricos sugerentes de panal, con gradiente céfalo caudal. Bandas parenquimatosas algo nodulares y retráctiles, de aspecto cicatricial en ambos ápices, mayor a izquierda donde existe marcada disminución de volumen. Opacidades en vidrio esmerilado parcheadas en la periferia de lóbulos superiores y más difusas en lóbulos inferiores. Moderado enfisema centrolobulillar. No se observa derrame pleural. Corazón de tamaño normal. Calcificaciones coronarias. No se observa derrame pericárdico. Leve dilatación de la aorta ascendente mide 36 mm. Tronco de la arteria pulmonar mide 28 mm. Placas de ateroma calcificadas en la pared de la aorta y troncos supraaórticos. Adenopatía subcarinal de 11 mm. Otra paracardíaca de 8 mm. Pequeña hernia hiatal. Nódulos densos ovalados de 9 mm en mama derecha y 8 mm en la izquierda. Disminución de la densidad hepática. No se observa lesiones óseas de aspecto agresivo. Cambios degenerativos multisegmentarios con acuñamiento de cuerpo vertebral torácico bajo.
Impresión: Examen técnicamente limitado por movimiento. Enfermedad pulmonar intersticial difusa fibrosante, con patrón concordante con posible UIP. Opacidades en vidrio esmerilado que pueden estar en contexto inflamatorio-infeccioso sobreagregado. Considerar COVID dentro del diagnóstico diferencial. Adenopatías mediastínicas de aspecto reactivo. Moderado enfisema pulmonar. Cambios fibrocicatriciales en ambos lóbulos superiores. Leve dilatación de la aorta ascendente. Ateromatosis aortocoronaria y de troncos supraaórticos. Esteatosis hepática. Nódulos mamarios bilaterales.